Tomografía computada de tórax
Hallazgos: Se logra adecuado contraste a nivel de arteria pulmonar y ramas segmentarias. No se observan defectos de llene sugerentes de trombos. Arteria pulmonar a nivel de la bifurcación de calibre normal. Cámaras cardiacas de tamaño normal, sin desviación de septo y con relación VD/VI menor a 1. Árbol tráqueo-bronquial principal permeable. Grandes vasos mediastínicos de trayecto y calibre normal. Pulmones bien insuflados, sin imágenes de condensación ni nódulos mayores a 3 mm. Atelectasias subsegmentaras bibasales. No se observa derrame pleural. No se observa linfonodos mediastínicos aumentados de tamaño. Nódulos tiroideos, el mayor de ellos de 6 mm. Leve dilatación de la vía biliar extrahepática, mide hasta 8 mm a nivel de colédoco proximal, sin factor obstructivo evidente. Espondilosis dorsal.
Impresión diagnóstica: Examen negativo para tromboembolismo pulmonar. Atelectasias subsegmentaras bibasales. Nódulos tiroideos Leve dilatación de la vía biliar extrahepática